TC de tórax
Hallazgos: Se obtiene contraste adecuado de la arteria pulmonar y sus ramas. El tronco de la arteria pulmonar se observa dilatado (3.3 cm.). No se observa imagen sugerente de trombo. No se observa dilatación de las arterias bronquiales. Dilatación de cámaras cardíacas derechas. Impresiona existir un jet de medio de contraste desde aurícula derecha a aurícula izquierda. Densidades irregulares y reticulares en ambos pulmones de distribución cortical y algo mayor hacia las bases. Se asocia en algunas áreas a densidades centro lobulillares. También se observa placas pleurales calcificadas en ambos hemitórax, la más grande en relación a la cúpula frénica derecha. No se observa linfonodos mediastínicos aumentados de tamaño.
Impresión: Signos de hipertensión pulmonar con sobre carga ventricular derecha. No se observa signos sugerentes de TEP crónico. Enfermedad pulmonar intersticial asociada a placas de engrosamiento pleural, compatible con asbestosis y enfermedad pleural relacionada al asbesto respectivamente. Probable foramen oval permeable con flujo de derecha a izquierda.